Informe de TC de tórax

Antecedentes clínicos:
Cáncer de próstata. Etapificación.

Hallazgos:
Tráquea y bronquios principales permeables. Estructuras vasculares mediastínicas de trayecto y calibre normales. No se observa linfonodos mediastínicos aumentados de tamaño. Corazón de tamaño normal. Pericardio fino. Densidad irregular de aspecto cicatricial en el vértice del lóbulo superior derecho, con tracción de la grasa extrapleural. No se observa derrame pleural. Pequeñas imágenes radiolúcidas en cuerpos vertebrales y esternón de aspecto no agresivo. Pequeño foco de enostosis en el cuerpo vertebral dorsal D4. Nodulo tiroideo derecho hipodenso de 7 mm.

Impresión diagnóstica:
Sin signos sugerentes de diseminación intratorácica de su enfermedad de base.